Hallazgos:
Tráquea y bronquios fuentes permeables. Engrosamiento bronquial difuso con predominio en lóbulos inferiores. Fenómenos de impactación mucosa en vía aérea periférica. Pequeños focos de condensación y atelectasia bibasales. Atelectasias lingulares. Linfonodos mediastínicos de hasta 9 mm. Corazón de tamaño conservado. Pericardio sin alteraciones. Grandes vasos mediastínicos de calibre y trayecto normales. Calcificaciones parietales del cayado aórtico y arterias coronarias. No se observa derrame pleural. Esqueleto torácico sin lesiones destructivas.

Impresión:
Focos de condensación y atelectasia bibasales. Ateromatosis aorto-coronaria.